DESCRIPCIÓN DE HALLAZGOS: Árbol traqueobronquial principal permeable. No observo focos de condensación ni masas pulmonares. Nódulo subpleural de 3 mm en segmento anterior del lóbulo superior derecho. No observo bronquiectasias. Bandas de aspecto atelectásico en lóbulo inferior izquierdo y lóbulo medio. Aorta torácica elongada y tortuosa. Silueta cardiaca de tamaño normal. No observo alteraciones pericárdicas. No observo derrame pleural. Nódulo densamente calcificado en la mama izquierda.
IMPRESIÓN: Moderado enfisema pulmonar. Nódulo indeterminado del lóbulo superior derecho, más probablemente de naturaleza benigna.